TC de tórax

Descripción de hallazgos:
Contraste adecuado de la arteria pulmonar, artefacto de movimiento respiratorio y cardíaco y adquisición en espiración. En estas condiciones, no se observa trombos en las ramas centrales de la arteria pulmonar. Tronco arterial pulmonar de calibre normal. Corazón de tamaño conservado. Calcificaciones coronarias y pequeña calcificación en el anillo mitral, no se observa derrame pericárdico. Aorta permeable y de calibre normal. Derrame pleural izquierdo moderado, sin signos de loculación y derrame derecho laminar. No se observaron adenopatías. Vía aérea principal permeable. Atelectasia parcial del lóbulo inferior izquierdo. Focos de condensación periféricos parcheados en el segmento apical del lóbulo superior derecho. Sin lesiones óseas de carácter agresivo.

Impresión diagnóstica:
Sin evidencias de tromboembolismo pulmonar. Derrame pleural izquierdo moderado y laminar derecho. Focos de vidrio esmerilado del lóbulo superior derecho, que pueden ser de origen inflamatorio.